Tomografía computada de tórax

Hallazgos:
Aorta torácica permeable y de calibre normal en todos los segmentos. No se observa flap de disección, hematoma intramural ni cambios inflamatorios periaórticos. Algunas finas placas de ateroma calcificadas parietales aórticas y en el origen del tronco arterial braquiocefálico derecho. Troncos supraaórticos permeables y de calibre normal, fina arteria vertebral izquierda que nace del arco aórtico. Tronco arterial pulmonar y sus ramas principales permeables y de calibre normal. Corazón de tamaño normal, no se observa derrame pericárdico, infiltración adiposa subendocárdica septoapical del VI. Ateromatosis coronaria, stent en arteria DA, algunas placas de ateroma calcificadas coronarias izquierdas proximales al stent. No se observan adenopatías ni derrame pleural. Vía aérea principal permeable. Mínima dilatación bronquiolar bibasal. No se observa focos de condensación ni nódulos pulmonares de morfología sospechosa. Focos parcheados de tenue vidrio esmerilado bilaterales peribroncovasculares en todos los lóbulos. Sin lesiones óseas de carácter agresivo. Nódulos hipodensos renales bilaterales, de aspecto quístico.

Impresión diagnóstica:
Ateromatosis aortocoronaria. Vidrio esmerilado bilateral, posiblemente de origen inflamatorio, puede corresponder p.ej. a la evolución de neumopatía viral. Posible secuela de infarto apical del VI.